TC de tórax

Hallazgos:
Árbol traqueo-bronquial principal permeable. Leve enfisema centrolobulillar y paraseptal. Bandas pleuroparenquimatosas apicales derechas. Atelectasia parcial del lóbulo medio. No se observa imágenes de condensación. Nódulo subpleural de 3 mm (imagen 137) en segmento superior del LID, de baja densidad y contornos bien definidos. Este nódulo estaba presente en la tomografía de diciembre y no presenta cambios. Superficies pleurales y pericardio sin alteraciones. Corazón de tamaño normal. Calcificaciones en arterias coronarias. Grandes vasos mediastínicos de trayecto y calibre normales. Calcificaciones parietales aórticas y en vasos supraaórticos. No se observan linfonodos mediastínicos ni axilares aumentados de tamaño. Esqueleto torácico sin lesiones infiltrativas ni traumáticas evidentes Catéter yugular derecho con extremo distal insinuado en aurícula derecha.

Impresión:
Pequeño nódulo en LID, inespecífico, sin cambios. Leve enfisema pulmonar. Atelectasia parcial del lóbulo medio. Ateromatosis aortocoronaria y de vasos supraaórticos.